Informe de TC de tórax
Descripción de hallazgos: Árbol traqueo-bronquial principal permeable. Algunas imágenes endoluminales en relación a la pared posterior del bronquio fuente derecho que impresionan corresponder a cúmulos de secreciones. Impactaciones mucosas en bronquios subsegmentarios del LII. Pulmones insuflados, con algunas atelectasias subsegmentarias basales izquierdas. No se observan imágenes de condensación ni nódulos sospechosos. Superficies pleurales y pericardio sin alteraciones. Corazón de tamaño normal. Grandes vasos mediastínicos de trayecto y calibre normales. Leve ateromatosis cálcica del arco aórtico. No se observan linfonodos mediastínicos aumentados de tamaño. Cambios degenerativos de columna dorsal. Esqueleto torácico sin lesiones traumáticas ni sustitutivas.
Impresión diagnóstica: Ateromatosis aórtica. Imágenes endoluminales en vía aérea principal con aspecto de secreciones